Tomografía computada de tórax

Descripción de hallazgos:
Árbol tráqueo-bronquial principal permeable. Grandes vasos mediastínicos de trayecto y calibre normal. Pequeños nódulos pulmonares bilaterales no mayores de 3 a 4 mm. de diámetro , sin variaciones respecto a examen previo. No han aparecido nuevos nódulos pulmonares. Pulmones bien insuflados, sin sombras de condensación. No se observa derrame pleural. No se observa linfonodos mediastínicos aumentados de tamaño. Corazón de tamaño normal.

Impresión diagnóstica:
Control cáncer renal operado. Nódulos sin cambios respecto a exámenes previos. Adenopatías axilares de leve menor tamaño que en Enero del 2010.